TOMOGRAFÍA COMPUTADA DE TÓRAX
DESCRIPCIÓN DE HALLAZGOS: Se logra adecuado contraste a nivel de arteria pulmonar y ramas segmentarias. No se observan defectos de llene sugerentes de trombos. Arteria pulmonar a nivel de la bifurcación mide 24 mm. Cámaras cardiacas de tamaño normal, sin desviación de septo y con relación VD/VI menor a 1. Árbol tráqueo-bronquial principal permeable. Grandes vasos mediastínicos de trayecto y calibre normal. Condensación atelectásica basal izquierda. Leve derrame pleural bilateral, asociado a atelectasia pasiva derecha. Adenopatía mamaria derecha de 14 mm y paracardiácas de hasta 13 mm. Nódulo tiroídeo izquierdo de 16 mm. Moderada a severa ascitis.
IMPRESIÓN: Examen negativo para tromboembolismo pulmonar. Condensación atelectásica basal izquierda. Derrame pleural bilateral, asociado atelectasia pasiva derecha. Adenopatías mediastínicas. Nódulo tiroideo izquierdo. Ascitis moderada a severa.